HALLAZGOS: Árbol traqueo-bronquial principal permeable. No se observa imágenes de condensación. Nódulo subsólido en el segmento apical del lóbulo superior derecho de 6 mm. (Imagen 76), evidenciado en estudio previo. Nódulo del lóbulo medio de 4 mm, sin cambios (imagen 116). Nódulo poligonal de 2 mm en el segmento basal lateral derecho (imagen 162), que antes medía 4 mm. Nódulo de 4 mm paracisural izquierdo (imagen 147). Sin variación de tamaño. No se observan otros nodulos. Superficies pleurales y pericardio sin alteraciones. Corazón de tamaño normal. Grandes vasos mediastínicos de trayecto y calibre normales. Ateromatosis cálcica coronaria leve No se observan linfonodos mediastínicos aumentados de tamaño. Esqueleto torácico sin lesiones traumáticas ni infiltrativas evidentes. Pequeña hernia hiatal por deslizamiento. Dos imágenes redondeadas hipodensas en parénquima esplénico, que pueden corresponder a quistes, sin variación significativa de tamaño.
IMPRESIÓN: Nódulos pulmonares bilaterales, sin variaciones. Ateromatosis cálcica coronaria leve.